Descripción de hallazgos: Adecuado contraste de la arteria pulmonar y sus ramas principales. No se observa defectos de llene sugerentes de trombos. Tronco arterial pulmonar de calibre normal, mide 25 mm. Cámaras cardíacas de tamaño normal. No se observa derrame pericárdico. Aorta permeable y de calibre conservado. No se identifica adenopatías mediastínicas. Vía aérea principal permeable. Extenso vidrio esmerilado difuso bilateral de predominio en lóbulos superiores, asociado a algunos focos de relleno alveolar en los segmentos anteriores de los lóbulos superiores. No se observa nódulos sospechosos. No se identifica derrame pleural. Esqueleto torácico sin lesiones destructivas.
Impresión: Sin evidencias de tromboembolismo pulmonar. Vidrio esmerilado y focos de condensación bilaterales de aspecto inflamatorio - infeccioso, compatibles con diagnóstico de referencia.